Descripción de hallazgos:
Se logra adecuada opacificación de la arteria pulmonar y de sus ramas principales, no identificando defectos de llene en el árbol arterial pulmonar compatible con trombos. Corazón de tamaño normal, con adecuada relación de las cámaras ventriculares. Tronco de la arteria pulmonar de calibre normal, mide 27 mm. Calcificaciones en vasos coronarios. Aorta torácica de calibre normal, con algunas placas calcificadas en arco. Pequeña calcificaciones parietales en origen de arteria subclavia izquierda. No se observa derrame pleural ni pericárdico. Vía aérea central principal permeable. No se identifican focos de condensación ni nódulos pulmonares sospechosos mayores de 5 mm Linfonodos mediastínicos menores de 10 mm. Esqueleto torácico sin lesiones agresivas. Cambios degenerativos en columna, mayores en segmentos visibles cervicales y lumbares. Disminución difusa de la densidad hepática.

Impresión:
Estudio sin evidencia de tromboembolismo pulmonar. Parénquima pulmonar sin alteraciones evidentes. Ateromatosis aórtica, coronaria y de vasos supraaórticos.